TC de tórax
Hallazgos: Vía aérea principal permeable. Ascenso del hemidiafragma derecho. No se observan focos de condensación. Cambios posquirúrgicos en el segmento posterior del lóbulo superior derecho, con clips quirúrgicos pleurales, atelectasia y bandas parenquimatosas densas. Nódulo de 4 mm en segmento lateral del lóbulo medio, sin cambios. No se observa derrame pleural ni neumotórax. No se observa linfonodos mediastínicos aumentados de tamaño. Corazón de tamaño normal. Grandes vasos mediastínicos de trayecto y calibre normales, con placas de ateroma calcificadas en la aorta, ramas supraaórticas y en las arterias coronarias. Imágenes de aspecto quístico hepáticas y en riñón derecho.
Impresión: Cambios de aspecto postquirúrgico en el lóbulo superior derecho. Ateromatosis aórtica, de troncos supraaórticos y coronaria.